Informe de TC de tórax
Descripción de hallazgos: Examen técnicamente adecuado, con buena opacificación de la arteria pulmonar y sus ramas. No se observa defectos de llene en el árbol arterial pulmonar compatibles con trombos. Tronco de la arteria pulmonar de calibre normal, mide 23 mm de diámetro. Cámaras cardiacas de tamaño conservado, con relación VD/VI < 1. Restantes vasos mediastínicos sin alteraciones. No se observa linfonodos mediastínicos aumentados de tamaño. Superficies pleurales y pericardio sin alteraciones. Árbol traqueo-bronquial principal permeable. Pulmones sin imágenes de condensación ni nódulos sospechosos. Banda atelectásica basal derecha. Leve enfisema de pulmonar de predominio centrolobulillar. Secuelas de fracturas costales anteriores bilaterales. No se observa lesiones óseas infiltrativas Nódulo cortical hipodenso renal derecho de aspecto quístico, de 25 mm. Hernias diafragmáticas posteriores con contenido adiposo.
Impresión diagnóstica: Examen sin evidencias de tromboembolismo pulmonar. Leve enfisema pulmonar.